Informe de TC de tórax
Hallazgos: Árbol traqueo bronquial principal permeable. Extensas opacidades de relleno alveolar comprometiendo los lóbulos superiores. En el lóbulo medio y lóbulo inferior se observa unos focos pequeños de condensación. Derrame pleural derecho de moderada cuantía. Derrame pleural izquierdo laminar. Escasos septos engrosados en las bases pulmonares. Sondas transesofágicas avanzadas hasta estómago. Línea venosa yugular derecha con su extremo distal en vena cava superior. Catéter de quimioterapia acodado, con su extremo distal en vena cava superior.
Impresión: Extensas opacidades de ocupación del espacio aéreor en ambos pulmones compatibles con focos neumónicos. Los septos engrosados en las bases pueden indicar algún grado de congestión pulmonar. Derrame pleural bilateral mayor a derecha.